Descripción de hallazgos:
Tráquea y bronquios principales permeables. Pulmones bien insuflados. No se observa focos de condensación ni nódulos mayores de 5 mm. Tenues opacidades centrolobulillares en lóbulos superiores compatible con bronquiolitis respiratoria. Bandas atelectasias basales bilaterales, mayores a izquierda. Superficie pleural y pericárdica sin alteraciones. Corazón de tamaño normal. Grandes vasos mediastínicos de trayecto y calibre normales. No se identifican linfonodos mediastínicos ni hiliares mayores de 10 mm. Hernia hiatal por deslizamiento, de mayor cuantía que en estudio previo. Leve espondilosis dorsal.

Impresión:
Sin evidencias de diseminación secundaria intratorácica. Hernia hiatal. Atelectasias basales izquierdas.